ANTECEDENTES CLÍNICOS: Cáncer renal operado, se compara con estudio de enero y agosto del 2017.
HALLAZGOS: Árbol traqueo-bronquial principal permeable. Leve engrosamiento nodular en el aspecto posterior del tercio medio de la tráquea torácica, de similar tamaño que en estudio de enero, mide 5 mm en el eje axial. Leve engrosamiento bronquial, mayor en los lóbulos inferiores. No se identifica focos de condensación ni nódulos sospechosos. No se identifica derrame pleural ni pericárdico. Corazón de tamaño normal, con calcificaciones de la válvula aórtica. Grandes vasos mediastínicos de trayecto y calibre normales. No se identifica adenopatías hiliares ni mediastínicas. No se identifica lesiones en el esqueleto torácico.
IMPRESIÓN: Examen sin evidencia de diseminación en el tórax. Engrosamiento parietal posterior de la tráquea, inespecífico y sin cambios.